Hallazgos:
Aorta torácica desde su origen sin segmentos estenóticos, aneurismático ni disecciones. Calcificaciones en el tronco aórtico y vasos supraaórticos. El tronco arteria pulmonar mide 30 mm. No se identifican defectos de llene del árbol arterial pulmonar, en este estudio no dirigido. Vasos supraaórticos de calibre normal, sin alteraciones. Resto de grandes vasos mediastínicos de trayecto y calibre normal. Corazón de tamaño normal, con adecuada relación VD / VI. Calcificaciones coronarias. Pleura y pericardio sin alteraciones. No se observan linfonodos mediastínicos ni hiliares mayores de 10 mm. Tráquea y bronquios principales permeables. No se observan focos de condensación pulmonar. Tampoco nódulos pulmonares sospechosos. Atelectasias subsegmentarias bibasales. También se observan atelectasias de aspecto redondeado a derecha. Tiroides aumentada de tamaño. Estructura vascular dilatada en el brazo izquierdo, impresiona corresponder a la fistula, que presenta formacion aneurismatica a nivel del arco cefalico en contexto de estenosis. En hombro derecho, aumento de volumen, pudiera estar en mismo contexto, asunque parcialmente visible, en estas condiciones pudiera estar trombosado. No se identifican lesiones traumáticas óseas. Cuerpos vertebrales con disminución de su densidad en la zona central, que puede estar en contexto de antecedentes.

Impresión diagnóstica:
Sin evidencia de síndrome aórtico agudo. Signos de estenosis de arcos cefalico en la fistula de hemodialisis a izquierda, aumento de volumen en hombro derecho que pudiera representar una formacion aneurismatica parlcialmente trombosado secundaria a mismo fenomeno. Correlacionar clinicamente. Ateromatosis aortocoronaria. Bocio difuso.